Hallazgos: Tráquea y bronquios principales permeables. Pulmones bien insuflados, sin imágenes de condensación. Opacidades en vidrio esmerilado peribroncovasculares en pulmón derecho de predominio en lóbulo superior. No se observa nódulos sospechosos. Superficies pleurales y pericardio sin alteraciones. Corazón de tamaño normal. Grandes vasos mediastínicos de trayecto y calibre normales. Calcificación en arteria coronaria descendente anterior. No se observa linfonodos mediastínicos mayores de 10 mm. No se observa lesiones óseas traumáticas ni destructivas. Nódulo tiroideo izquierdo hipodenso, mide 13 mm en su eje mayor (antes 10 mm). Reservorio en hemitórax derecho con catéter con extremo distal en vena cava superior.
Impresión diagnóstica: Examen sin evidencia de metástasis de primario conocido. Opacidades en vidrio esmerilado pulmonares derechas, de aspecto inflamatorio-infeccioso. Ateromatosis coronaria. Nódulo tiroideo izquierdo.